Informe de TC de tórax

Hallazgos:
Estructura y densidad ósea conservada. No se observan lesiones óseas traumáticas ni destructivas en este estudio. Articulaciones esterno-claviculares, acromio-claviculares, gleno-humerales, costo-vertebrales y costo-transversas de amplitud normal, congruentes, sin presencia de fenómenos erosivos. Articulaciones interapofisiarias sin alteraciones. Espacios discales de altura conservada. Planos musculares simétricos, sin alteraciones evidentes. No se observan lesiones focales en el espesor del tejido celular subcutáneo. Arbol traqueo-bronquial principal permeable. Pulmones bien insuflados, sin imágenes nodulares ni focos de condensación. No se observa derrame pleural.

Impresión:
Examen sin hallazgos patológicos.